TC de tórax
Descripción de hallazgos: Vía aérea principal permeable. No se observan focos de condensación. No se observan nódulos sólidos. Opacidad nodular subsólida en el segmento superior del LID, de 11 mm (imagen 245) Superficie pleural y pericardio sin alteraciones. No se observan adenopatías mediastínicas ni hiliares. Corazón de tamaño normal. Grandes vasos mediastínicos de trayecto y calibre conservado. El tronco de la arteria pulmonar mide 26 mm de diámetro. No se observa lesiones óseas traumáticas ni destructivas. Cambios post-quirúrgicos en la mama izquierda.
Impresión: Nódulo subsólido en el LID. Se sugiere control.